Informe de TC de tórax
Descripción de hallazgos: Tráquea y bronquios principales permeables. Imagen nodular en la tráquea torácica distal que se resuelve tras maniobra tusiva correspondiente a secreciones. Bandas parenquimatosas en ambas bases pulmonares de aspecto atelectásico. A izquierda hay un contorno nodular en el segmento anteromedial del lóbulo inferior que mide 8 mm. No observo áreas de condensación. En el mediastino no se demuestra adenopatías, el corazón y los grandes vasos de calibre y trayecto normal. Pericardio fino, sin derrame. Esófago torácico de características normales.
Impresión diagnóstica: Atelectasias bibasales, una de ellas asociada a un nódulo pulmonar en el segmento anteromedial del lóbulo inferior izquierdo. Se sugiere controlar con tomografía computada en 3 - 6 meses para evaluar evolutividad. No se demostró áreas de consolidación en el parénquima pulmonar que sugiera neumonia.